TOMOGRAFÍA COMPUTADA DE TÓRAX

HALLAZGOS:
Árbol traqueo-bronquial principal permeable. Pulmones sin imágenes de condensación ni nódulos mayores de 4 mm. Finas bandas atelectásicas basales izquierdas. Superficies pleurales y pericardio sin alteraciones. Corazón de tamaño normal, con menor densidad sanguínea de lo habitual con respecto al miocardio, hallazgo que puede estar en contexto de anemia. Grandes vasos mediastínicos de trayecto y calibre normales. Calcificaciones en vasos coronarios y aorta. No se observan linfonodos mediastínicos mayores de 10mm. Glándula tiroides aumentada de tamaño principalmente a expensas del lóbulo izquierdo, de aspecto heterogéneo y con nódulos parcialmente calcificados. Esqueleto torácico sin lesiones traumáticas ni infiltrativas evidentes.

IMPRESIÓN:
Ateromatosis aortocoronaria. Bocio nodular.